Antecedentes:
Fibrosis pulmonar.

Hallazgos:
Tráquea y bronquios permeables. Signos enfermedad pulmonar intersticial caracterizado por opacidades lineales y densidades irregulares bilaterales asociado a aumento de atenuación en vidrio esmerilado y bronquiectasias por tracción, hallazgos que predominan en la regiones basales. Escasas imágenes de panalización en la regiones inferiores, algunas de las cuales se confunden con enfisema paraseptal. No se observan focos de condensación, nódulos ni signos de atrapamiento aéreo. Superficies pleurales normales, sin derrame. Placas de ateroma calcificada en la pared aórtica. Tronco de la arteria pulmonar de calibre conservado. Corazón de tamaño normal. Linfonodos mediastínicos levemente aumentados de tamaño. No se observan lesiones óseas.

Impresión diagnóstica:
Hallazgos compatibles con enfermedad pulmonar intersticial fibrosa con patrón de posible neumonía intersticial usual (UIP).